Hallazgos: Examen técnicamente adecuado, con buena opacificación de la arteria pulmonar y sus ramas. No se observan defectos de llene en el árbol arterial pulmonar compatibles con trombos. Tronco de la arteria pulmonar de 27 mm de diámetro. Cámaras cardiacas de tamaño conservado, con relación VD/VI < 1. Ateromatosis cálcica coronaria. Grandes vasos mediastínicos sin alteraciones. No se observan linfonodos mediastínicos aumentados de tamaño. Superficies pleurales y pericardio sin alteraciones. Árbol traqueo-bronquial principal permeable. Pulmones hipoinsuflados. Condensación - Atelectasia casi total de ambos lóbulos inferiores. Atelectasias subsegmentarias en el lóbulo superior izquierdo. Esqueleto torácico sin lesiones. Cambios postquirúrgicos en relación a tiroidectomía total reciente.
Impresión diagnóstica: Examen sin evidencias de tromboembolismo pulmonar. Condensación - Atelectasia casi total de ambos lóbulos inferiores considerar entre las posibles etiologías a neumonía aspirativa. Ateromatosis cálcica coronaria.